Hallazgos:
Árbol tráqueo-bronquial principal permeable. Engrosamiento parietal bronquial bilateral. Bronquiectasias cilíndricas bilaterales de predominio hacia los lóbulos inferiores asociadas a nódulos centrolobulillares con morfología de árbol en brote, que impresiona corresponder a áreas de impactación mucosa. Se identifica un foco de condensación el segmento basal posterior del lóbulo inferior derecho. Pequeño quiste de 8 mm en el lóbulo inferior derecho. No se identifican nódulos sospechosos. Grandes vasos mediastínicos de trayecto y calibre normal. No se observa derrame pleural. No se observa linfonodos mediastínicos aumentados de tamaño. Ganglio paratraqueal derecho de 10 mm. Corazón de tamaño normal. Bocio importante. Esqueleto óseo sin imágenes destructivas ni infiltrativas.

Impresión:
Bronquiectasias cilíndricas asociada a impactación mucosa de predominio hacia los lóbulos inferiores, plantear como posibilidad diagnóstica etología aspirativa. Foco de condensación en el lóbulo inferior derecho. Bocio.